Tomografía computada de tórax
Hallazgos: Adecuado contraste en arteria pulmonar. Defectos de llene endoluminales compatibles con trombos a nivel de las ramas segmentarias de lóbulos superior, medio e inferior del pulmón derecho y segmentarias del lobulo superior izquierdo. Arteria pulmonar de calibre normal. Relación cámaras ventriculares derecha/izquierda menor a 1. Árbol tráqueo-bronquial principal permeable. Grandes vasos mediastínicos de trayecto y calibre normal. Pulmones bien insuflados, sin sombras de condensación ni nódulos. Banda atelectásica subsegmentaria en lóbulo inferior izquierdo. No se observa derrame pleural. No se observa linfonodos mediastínicos aumentados de tamaño. Corazón de tamaño normal.
Impresión diagnóstica: Tromboembolismo pulmonar segmentario bilateral, sin signos de sobrecarga del ventrículo derecho.